INFORME DE TC DE TÓRAX

DESCRIPCIÓN DE HALLAZGOS:
Tubo traqueal en situación baja, a 7 mm de la carina. Bronquios principales permeables. En la pared posterior de la tráquea, a 2,9 cm. de la carina se observa pérdida de continuidad la pared, que sugiere una rotura en la membrana posterior. El área de interrupción mide 3 mm aproximadamente. Neumotórax bilateral, leve a derecha y laminar a izquierda. Extensas opacidades en vidrio esmerilado bilaterales difusas, asociado a algunas condensaciones de distribución periférica y peribronquial. No se observa derrame pleural. Corazón de tamaño normal. Calcificaciones coronarias. Grandes vasos del mediastino permeables y de calibre normal. Extenso neumomediastino. Esófago con sonda enteral avanzada hacia el abdomen. No se observan linfonodos mediastínicos significativamente aumentados de tamaño. No se observa lesión ósea destructiva del esqueleto torácico. Extenso enfisema de partes blandas de la pared torácica, miembros superiores y cuello.

IMPRESIÓN:
Extenso neumomediastino y enfisema de las partes blandas la pared torácica. Leve neumotórax a derecha y laminar a izquierda. Solución de continuidad en la membrana posterior de la tráquea, sospechoso de una rotura este nivel. Extensas opacidades en vidrio esmerilado, junto a condensaciones. Dentro del diagnóstico diferencial considerar compromiso secundario a su enfermedad de base o compromiso infeccioso. Ateromatosis coronaria.